Tomografía computada de tórax

Hallazgos:
Árbol traqueo-bronquial principal permeable. Secreciones en el lumen de la tráquea. Pulmones sin imágenes de condensación. Dos pequeños nódulos sólidos de 4 mm adyacentes a la cisura mayor izquierda. No se observa nódulos sospechosos. Enfisema paraseptal leve y centrolobulillar moderado a severo, de predominio en lóbulos superiores, con bulas apicales derechas. Opacidades reticulares y en banda en regiones basales mediales de los lóbulos inferiores. Engrosamiento pleuropulmonar apical bilateral, mayor a derecha. Bronquiectasias aisladas en el segmento apical del LSD. En la superficie pleural parietal se identifican placas con densidad de partes blandas, no calcificadas, ubicadas en el tercio medio de la pared anterior derecha, la mayor de 60 x 7 mm y otras en los ángulos costovertebrales, la mayor a derecha mide 74 x 13 mm. No se observa afectación de la pleura mediastínica. No se observa derrame pleural. Superficie pericárdica sin alteraciones. Corazón de tamaño normal. Grandes vasos mediastínicos de trayecto y calibre normales. Calcificaciones parietales del arco aórtico y porción descendente. Linfonodo de 8 mm hiliar derecho. No se observan linfonodos mediastínicos aumentados de tamaño. Espondilosis dorsal. No se observa lesiones óseas destructivas. Pequeño quiste cortical exofítico de 7 mm en el riñón izquierdo.

Impresión:
Placas pleurales bilaterales de predominio derecho, inespecíficas, pueden ser secundarias a exposición a asbesto. Enfisema pulmonar moderado a severo, con bulas apicales derechas. Ateromatosis aórtica.